TC de tórax
Descripción de hallazgos: Vía aérea principal permeable. Extenso enfisema pulmonar de predominio centrolobulillar. Opacidades pulmonar reticulares asociadas a bronquiolectasias por tracción de distribución periférica y basal. No se observa panalización. No se observa focos de condensación. Atelectasia del lóbulo medio. Nódulos de 3 mm en el lóbulo superior izquierdo (imagen 20) y de 5 mm en segmento apical de lóbulo superior derecho (imagen 36). Opacidades nodulares retráctiles en el lóbulo superior derecho, la mayor de 15 mm aproximadamente. Derrame pleural laminar izquierdo. Grandes vasos mediastínicos permeables, con extensas placas parietales parcialmente calcificadas aórticas y en troncos supraaórticos, con varias de superficie irregular en la aorta descendente. Corazón de tamaño conservado. Calcificaciones coronarias. Linfonodos mediastínicos paratraqueales superiores, subcarinal, retrocrurales y paraesofágicos aumentados de tamaño hasta 19 mm en el eje menor. Calcificaciones hiliares derechas. Engrosamiento parietal concéntrico extenso del esófago distal, que se extiende desde el nivel de la carina hacia caudal, con obliteración de su lumen y dilatación proximal. Esqueleto torácico sin lesiones destructivas.
Impresión diagnóstica: Engrosamiento parietal concéntrico de esófago distal concordante con diagnóstico de referencia. Adenopatías mediastínicas. Atelectasia del lóbulo medio. Nódulos pulmonares bilaterales y opacidades nodulares pulmonares derechas de naturaleza indeterminada. Enfisema pulmonar asociado a fibrosis. Extensa ateromatosis aortocoronaria y de troncos supraaórticos. Derrame pleural laminar izquierdo.